Descripción de hallazgos: Tráquea y bronquios principales permeables, de calibre normal. Cambios quirúrgicos de lobectomía superior izquierda. Ha aparecido un nódulo sólido en el segmento apical del lóbulo superior derecho, que mide 4 mm (imagen 12). El nódulo en vidrio esmerilado del segmento posterior del lóbulo superior derecho ha aumentado de tamaño, ahora mide 19 mm versus 15 mm en estudio previo (imagen 105), resto de las opacidades en vidrio esmerilado persisten sin variación significativa de su tamaño. La lesión quística multilocular del segmento anterior del lóbulo superior derecho impresiona estable, mide 16 mm, la pared de similar grosor. Sin derrame pleural ni neumotórax. Trazas de enfisema centrilobulillar. No se observa linfonodos mediastínicos mayores de 10 mm. Corazón de tamaño aumentado por dilatación de la aurícula izquierda. Sin derrame pericárdico. Grandes vasos mediastínicos de trayecto y calibre normal. Ateromatosis parcialmente calcificada en aorta, vasos coronarios y supraaórticos. Cambios degenerativos de columna vertebral. Esqueleto torácico sin lesiones infiltrativas. Mastectomía izquierda. Clips en mama derecha. Nódulo sólido con pequeñas calcificaciones bien delimitada en relación al aspecto lateral del músculo recto izquierdo del abdomen, de 29 mm, inespecífica y presente en estudio previo.
Impresión: Significativo aumento de tamaño de un nódulo en vidrio del lóbulo superior derecho, sospechoso de una lesión neoplásica. Aparición de pequeño nódulo sólido en el lóbulo superior derecho, de naturaleza indeterminada. Estabilidad de la lesión quística del lóbulo superior derecho y de los restantes nódulos subsólidos bilaterales. Enfisema pulmonar. Ateromatosis aortocoronaria y de vasos supraaórticos.